Tomografía computada de tórax
Descripción de hallazgos: Tráquea y bronquios principales permeables. Extenso foco de consolidación con broncograma aéreo del lóbulo inferior derecho, y múltiples focos de consolidación peribronquiales en el lóbulo inferior izquierdo, los que han aumentado de tamaño con respecto control previo. Persiste atelectasia cicatricial parcial con una pequeña lesión cavitaria y algunas bronquiectasias asociadas en el segmento apical posterior del lóbulo superior izquierdo. Las opacidades en árbol en brote en el segmento apical del lóbulo superior derecho y superiores de ambos lóbulos inferiores no han variado. No observo derrame pleural. Corazón y vasos mediastínicos sin alteraciones. No observo adenopatías mediastínicas. Reemplazo adiposo generalizado de los planos musculares en el contexto de su enfermedad de base.
Impresión: Extensa consolidación del lóbulo inferior derecho, y foco bronconeumónico del lóbulo inferior izquierdo que han aumentado con respecto a control previo. Atelectasia cicatricial parcial del lóbulo superior izquierdo y focos de bronquiolitis en ambos lóbulos superiores que plantea infección por micobacteria, estables.